TC de tórax

Descripción de hallazgos:
Tráquea y bronquios permeables, de calibre conservado. Escasas imágenes de enfisema pulmonar. Tenues opacidades nodulares en los lóbulos superiores, en vidrio esmerilado. No se observan focos de condensación ni nódulos mayores de 3 mm. No se observa derrame pleural. Banda atelectásica basal izquierda. Superficies pleurales normales, sin derrame. Grandes vasos de trayecto y calibre conservado. Corazón de tamaño normal. Discreto engrosamiento pericárdico. Linfonodos hiliares y mediastínicos normales.

Impresión:
Escasas imágenes de enfisema pulmonar. Signos de bronquiolitis respiratoria.